Informe de TC de tórax

Hallazgos:
Árbol tráqueo-bronquial principal permeable. Grandes vasos mediastínicos de trayecto y calibre normal. Pulmones bien insuflados, sin sombras de condensación ni nódulos. Fenómenos hipoventilatorios que revierten en prono. No se observa derrame pleural. No se observa linfonodos mediastínicos aumentados de tamaño. Corazón de tamaño normal. No se evidencian cuerpos extraños ni engrosamiento esofágico

Impresión:
Examen sin hallazgos patológicos.